TOMOGRAFÍA COMPUTADA DE TÓRAX
HALLAZGOS: Árbol tráqueo-bronquial principal permeable. Grandes vasos mediastínicos de trayecto y calibre normal. Pulmones bien insuflados. Se identifican opacidades nodulares en segmento anterior del LSI que mide 11 mm. y segmento posterior del LII que mide 12 mm. Opacidad reticular asociado engrosamiento peribroncovascular en segmento apicoposterior del LSI No se observa derrame pleural. No se observa linfonodos mediastínicos aumentados de tamaño. Corazón de tamaño normal. Nódulo en lóbulo tiroídeos derecho de 7mm.
IMPRESIÓN: Opacidades nodulares izquierdas posiblemente inflamatorias. Parece menos probable lesiones secundarias. Se sugiere control.